Tomografía computada de tórax
Hallazgos: Árbol tráqueo-bronquial principal permeable. Grandes vasos mediastínicos de trayecto y calibre normal. Pulmones bien insuflados, sin imágenes de condensación. Densidades parenquimatosas lineales e irregulares en tercio medio y lóbulos inferiores bilaterales que pueden corresponder a atelectasias subsegmentarias. Nódulo sólido de 5 mm en segmento basal lateral de aspecto inespecífico. No se observa derrame pleural. No se observa linfonodos mediastínicos aumentados de tamaño. Corazón de tamaño normal. Cambios degenerativos de columna dorsal.
Impresión diagnóstica: Examen sin evidencias de hemorragia alveolar. Atelectasias subsegmentaria bilaterales de predominio en lóbulos inferiores. Nódulo sólido de 5 mm en lóbulo inferior derecho de naturaleza indeterminada.